Informe de TC de tórax
Hallazgos: Árbol tráqueo-bronquial principal permeable. Grandes vasos mediastínicos de trayecto y calibre normal. Placa de ateroma calcificado en la aorta. Pulmones bien insuflados, sin imágenes de condensación. En las regiones subpleurales de ambos lóbulos inferiores se observan opacidades, probablemente de origen hipoventilatorio, que desaparecen en decúbito prono. No se observan nódulos. No se observa derrame pleural. No se observa linfonodos mediastínicos aumentados de tamaño. Corazón de tamaño normal. En el tercio inferior del esófago se observa material de sutura de cirugía gástrica.
Impresión diagnóstica: Examen sin signos de diseminación pulmonar de su patología de base. Ateromatosis aortica.